Informe de TC de tórax

Descripción de hallazgos:
Examen técnicamente adecuado, con buena opacificación de la arteria pulmonar y sus ramas. Se observan múltiples defectos de llene endovasculares en el árbol arterial pulmonar compatibles con trombos a nivel de la rama del LSD, segmentos basal lateral y basal posterior del LID, segmentos anterior y ápico-posterior del LSI, língula, arteria interlobar izquierda y segmento basal ántero-medial del LII. Tronco de la arteria pulmonar de 31mm de diámetro. Relación VD/VI < 1. Grandes vasos mediastínicos sin alteraciones. Linfonodos mediastínicos de tamaño normal. Corazón de tamaño normal. Superficies pleurales y pericardio sin alteraciones. Árbol traqueo-bronquial principal permeable. Pulmones adecuadamente insuflados, sin imágenes de condensación ni nódulos. Esqueleto torácico sin lesiones.

Impresión:
Tromboembolismo pulmonar lobar y segmentario bilateral, sin signos de sobrecarga venticular derecha.